TC de tórax

Hallazgos:
Árbol traqueo-bronquial principal permeable. Dilatación bronquial cilíndrica en los lóbulos superiores, sin variaciones significativas. Pequeño nódulo sólido de 2 mm en el segmento lateral del lóbulo medio (imagen 199), que pudiera corresponder a impactación mucosa. Persiste sin cambios el pequeño nodulo calcificado de 2 mm de diámetro en el segemento basal anteromedial del LII (imagen 298). No se observan otros nódulos. No han aparecido focos de condensación. Engrosamiento pleuroparenquimatoso apical bilateral, sin cambios significativos. No se identifica derrame pleural ni neumotórax. Corazón de tamaño normal. Grandes vasos mediastínicos de trayecto y calibre conservados. Tronco de arteria pulmonar mide 22 mm. Leve dilatación de arterias bronquiales hasta 3 mm. Leve ateromatosis aórtica y en vasos supraorticos. No se observan adenopatías mediastínicas, hiliares ni axilares. No han aparecido lesiones óseas de aspecto agresivo. Persisten los focos de enostosis en el cuerpo vertebral de C7 y en el pedículo derecho de L1, sin cambios. Reservorio de quimioterapia en región infraclavicular derecha, con extremo distal en vena cava superior, sin cambios de posición. Resto del estudio no ofrece nuevos hallazgos relevantes que consignar.

Impresión diagnóstica:
Tomografía computada de tórax sin evidencia de diseminación de primario conocido. Resto sin cambios.